TOMOGRAFÍA COMPUTADA DE TÓRAX

HALLAZGOS:
Árbol traqueo bronquial principal permeable. No se observa nódulos pulmonares. Estructuras vasculares mediastínicas sin alteraciones. No se observan linfonodos mediastínicos aumentados de tamaño. Cámaras cardíacas de tamaño normal. No se observa derrame pleural ni derrame pericárdico.

IMPRESIÓN DIAGNÓSTICA:
Examen sin signos de extensión intratorácica de su enfermedad de base.